Tomografía computada de tórax

Hallazgos:
Arbol tráqueo bronquial principal permeable. En el parénquima pulmonar no observo nódulos ni signos de enfermedad pulmonar intersticial tampoco foco de condensación. A nivel del mediastino no se demuestra adenopatías. La aorta y la arteria pulmonar son de calibre normal. Corazón de tamaño normal, no hay alteraciones pericárdicas.

Impresión diagnóstica:
Examen sin evidencias de extensión intratorácica de su enfermedad de base y sin cambios significativos respecto a estudio previo disponible.